HALLAZGOS:
Árbol traqueo-bronquial principal permeable. Atelectasias subsegmentarias bibasales, de predominio en el lóbulo inferior izquierdo. No se observan imágenes de condensación ni nódulos sospechosos. Superficies pleurales y pericardio sin alteraciones. Derrame pleural laminar bilateral. Corazón de tamaño normal. Grandes vasos mediastínicos de trayecto y calibre normales. Como variante anatómica el tronco braquiocefálico y la arteria carótida común izquierda nacen desde de un tronco común desde el arco aórtico. No se observan linfonodos mediastínicos mayores de 10 mm de diámetro menor. En el tercio distal del esófago, en el aspecto izquierdo, se identifica material denso probablemente secundario a hemostasia de endoscopia digestiva realizada. Leve aumento de la densidad del tejido adiposo mediastínico, sin identificar colecciones ni neumomediastino. Esqueleto torácico sin lesiones traumáticas ni destructivas evidentes.

IMPRESIÓN:
Cambios de aspecto inflamatorio del tejido adiposo mediastínico, sin colecciones. Derrame pleural laminar bilateral. Atelectasias subsegmentarias bibasales, de predominio en el lóbulo inferior izquierdo.